TC de tórax
Hallazgos: Árbol tráqueo-bronquial principal permeable. Grandes vasos mediastínicos de trayecto y calibre normal. Cambios de aspecto cicatricial en ambas cúpulas pulmonares. Enfisema centrolobulillar y paraseptal de predominio en lóbulos superiores. Nódulo de bordes irregulares, con broncograma aéreo en su interior de 25 x 20 mm. en el segmento superior del lóbulo inferior izquierdo Nódulo poligonal de 5 mm. en el segmento anterior del lóbulo superior derecho, de aspecto benigno. Nódulos de 3,5 y 4 mm. en los segmentos basal anterior y lateral del lóbulo inferior derecho. No se observa derrame pleural. No se observa linfonodos mediastínicos aumentados de tamaño. Corazón de tamaño normal. Nódulo hipodenso suprarrenal izquierda de 10 mm. Se identifica en el segmento VII del hígado una lesión de 15 mm. de diámetro mayor, la cual realza en fase contrastada.
Impresión: Nódulo de aspecto neoplásico del lóbulo inferior izquierdo. Pequeños nódulos pulmonares basales derechos, de naturaleza indeterminada. Nódulo suprarrenal izquierdo, probablemente un adenoma. Lesión focal hepática. Se sugiere estudio dirigido con RM. de hígado.